Hallazgos: Vía aérea principal permeable. No se observa focos de condensación. Enfisema paraseptal y centrolobulillar bilateral, mayor en lóbulos superiores. No se observa nódulos pulmonares sospechosos. No se observa derrame pleural. Grandes vasos del mediastino de calibre y trayecto conservado. Corazón de tamaño normal. Calcificación en arterias coronarias. Linfonodos mediastínicos menores de 10 mm.
Impresión diagnóstica: Enfisema pulmonar. Ateromatosis cálcica de arterias coronarias.